Tomografía computada de tórax

Hallazgos:
Examen técnicamente adecuado, con buena opacificación de la arteria pulmonar y sus ramas. No se observan defectos de llene en el árbol arterial pulmonar compatibles con trombos. Tronco de la arteria pulmonar de 37 mm de diámetro. Cámaras cardiacas de tamaño conservado, con relación VD/VI < 1. Grandes vasos mediastínicos sin alteraciones. No se observan linfonodos mediastínicos aumentados de tamaño. Superficies pleurales y pericardio sin alteraciones. Árbol traqueo-bronquial principal permeable. Significativo aumento en número y extensión de las focos condensación que compromete todos los lóbulos pulmonares Esqueleto torácico sin lesiones. Cambios degenerativos en columna cervical y dorsal.

Impresión:
Examen sin evidencias de tromboembolismo pulmonar. Significativo aumento de la extensión de los focos de condensación con neumonía por covid. Dilatación del tronco de la arteria pulmonar, sin cambios.